Hallazgos: Tráquea permable, con pequeños traqueoceles posterolaterales derechos. Contenido con aspecto de secreciones en bronquio principal derecho, bronquio intermediario y algunos bronquios segmentarios. Restantes bronquios principales se encuentran permeables. Parénquima pulmonar sin focos de condensación. Engrosamiento intersticial bilateral presente en todos los lóbulos pulmonares, con gradiente ápico-basal, de predominio periférico, con algunas áreas de compromiso peribroncovascular, asociado a bronquiectasias y bronquiolectasias por tracción, sin panalización como hallazgo predominante. Esto se acompaña de opacidades en vidrio esmerilado de distribución parcheada y algunos lobulillos de menor densidad, especialmente en el lóbulo superior derecho. No se observa patrón nodular ni quistes pulmonares. No se identifica nódulos pulmonares sospechosos. Pleuras y pericardio sin alteraciones. Corazón de tamaño normal. Grandes vasos mediastínicos de calibre y trayecto normales. Ateromatosis cálcica de válvula aórtica, coronarias, aorta y ramas supraaórticas. Como variante anatómica se identifica origen común del tronco braquiocefálico y la arteria carótida común izquierda. No se observa adenopatías mediastínicas ni hiliares. No se observa lesiones óseas traumáticas ni destructivas. Vesícula en porcelana. Aneurisma calcificado de la arteria esplénica de 8 mm.
Impresión: Enfermedad pulmonar intersticial difusa, con fibrosis. El vidrio esmerilado asociado es inespecífico, puede ser de origen inflamatorio residual o ser parte de la fibrosis. Se sugiere controlar. Ateromatosis aortocoronaria y de ramas supra aórticas. Vesícula en porcelana.